TC de tórax

Antecedentes:
Síndrome coronario agudo sin supradesnivel del ST, enfermedad severa de los vasos, estudio preoperatorio.

Descripción de hallazgos:
Vía aérea principal permeable. Opacidades lineales y reticulares pulmonares bilaterales de distribución periférica y predominio basal, con bronquiolectasias por tracción. No se observa panalización. Opacidades en vidrio esmerilado parcheadas de predominio peribroncovascular, en los segmentos posteriores de los lóbulos superiores y basales de los lóbulos inferiores. No se identifica nódulos pulmonares sospechosos. No se observa derrame pleural. Grandes vasos mediastínicos de calibre conservado. Calcificaciones parietales aórticas en todos sus segmentos, especialmente en el arco y aorta descendente. Calcificaciones de troncos supraaórticos y severa de arterias coronarias. Corazón de tamaño conservado. No se observa derrame pericárdico. Linfonodos mediastínicos prevasculares, paratraqueales superiores e inferiores derechos, subaórticos y subcarinales aumentados de tamaño hasta 12 mm. Pequeña hernia hiatal por deslizamiento. Esqueleto torácico sin lesiones infiltrativas. Secuelas de fracturas costales posteriores izquierdas.

Impresión:
Enfermedad pulmonar difusa con elementos de fibrosis. Vidrio esmerilado bilateral, que puede ser de origen inflamatorio. Ateromatosis aortocoronaria. Adenopatías mediastínicas.